TC DE TÓRAX

DESCRIPCIÓN DE HALLAZGOS:
Gran masa pulmonar, que se extiende desde segmento anterior del lóbulo superior izquierdo a língula, con amputación del bronquio segmentario a este nivel, presenta cavitaciones centrales y áreas de atenuación en vidrio esmerilado periféricas, mide 84 x 123 x 116 mm. Contacta el pericardio, pleura y ampliamente la pared torácica, se asocia a múltiples nódulos, algunos de ellos cavitados, ubicados en lóbulo superior e inferior izquierdo el mayor de ellos de 33 mm en segmento basal posterior izquierdo. Además se identifican nódulos de 5 y 2 mm en lóbulo medio y otro de 4 mm en segmento basal lateral del lóbulo inferior derecho. Áreas de enfisema paraseptal en ambos lóbulos superiores. Adenopatía subaórtica de 34 mm (grupo 5), que comprime la vena pulmonar superior izquierda. Grandes vasos mediastínicos de trayecto y calibre normal. No se observa derrame pleural. Corazón aumentado de tamaño, con electrodos de marcapaso en aurícula y ventrículo derechos.

IMPRESIÓN:
Gran masa pulmonar izquierda de aspecto maligno, con extensión a pericardio, pleura y pared torácica, asociada a nódulos metastásicos en el mismo pulmón. Adenopatía subaórtica.